TC de tórax

Hallazgos:
Árbol tráqueo-bronquial principal permeable. Pulmones bien insuflados, sin imágenes de condensación. Disminución significativa en número, tamaño y densidad de los nódulos sólidos y sub sólidos bilaterales de distribución al azar, p.ej. los nódulos de mayor tamaño que se ubicaban en los segmentos posterior del LSD, superior del LID, ápico posterior del LSI y superior del LII, que antes medían hasta 8 mm, actualmente no superan los 4 mm de diámetro mayor y algunos incluso han resuelto. No han aparecido nuevos nódulos pulmonares. Trazas de enfisema centroacinar. Superficie pleural y pericardio sin alteraciones. Grandes vasos mediastínicos de trayecto y calibre normal. Corazón de tamaño normal. Calcificaciones en plano valvular aórtico y vasos coronarios. Linfonodos mediastínicos menores de 10 mm. Linfonodo epipericárdico derecho de 4 mm. No se observan lesiones óseas destructivas en el esqueleto torácico.

Impresión:
Significativa disminución en número, tamaño y densidad de los nódulos metastásicos pulmonares bilaterales que eran visibles en 2016. Trazas de enfisema pulmonar. Ateromatosis coronaria.